Tomografía computada de tórax
Descripción de hallazgos: Árbol traqueo-bronquial principal permeable. No se identifican focos de condensación. Tráquea y bronquios permeables, de calibre conservado. Leve engrosamiento bronquial bilateral. No se observan focos de condensación. Los cambios cicatriciales apicales bilaterales conocidos no muestran cambios. Nódulos pulmonares menores de 5 mm que no presentan cambios significativos respecto a estudio precedente. No se demostró nuevos nódulos pulmonares. Leve enfisema pulmonar de predominio paraseptal mayor en las regiones superiores, de similar cuantía. Superficie pleural y pericardio sin alteraciones. Corazón de tamaño normal. Grandes vasos mediastínicos de calibre y trayecto conservados. No se identifican linfonodos mediastínicos aumentado de tamaño. Estructura ósea sin lesiones destructivas o infiltrativas. Se ha instalado reservorio de quimioterapia yugular derecho con extremo distal en vena cava superior.
Impresión diagnóstica: Nódulos pulmonares bilaterales de naturaleza indeterminada, sin cambios. Enfisema pulmonar, estable.